TC de tórax

Hallazgos:
Adecuado contraste de la arteria pulmonar y sus ramas principales. No se observa defectos de llene sugerentes de trombos de tipo agudo ni crónico. El tronco arterial pulmonar mide 34 mm. Corazón aumentado de tamaño, a expensas de las cámaras derechas, con una relación VD/VI mayor de 1. Dilatación sacular del septo interauricular hacia la aurícula izquierda de aproximadamente 19 x 23 mm. Calcificaciones en arterias coronarias. No se observa derrame pericárdico. Aorta torácica de calibre normal, con placas de ateroma parcialmente calcificadas parietales y en los troncos supraaórticos, los que se encuentran elongados. Linfonodos mediastínicos aumentados de tamaño hasta 14 mm en la región subcarinal. Linfonodos hiliares bilaterales de hasta 14 mm. Vía aérea principal permeable. No se observa focos de condensación. Opacidades reticulares y en vidrio esmerilado pulmonares bilaterales de predominio periférico y mayor hacia las bases, asociadas a bronquiectasias y bronquiolectasias por tracción, un quiste pulmonar en el lóbulo inferior izquierdo 40 mm y áreas de menor densidad del parénquima con disminución del número de sus estructuras vasculares, sugerentes deáreas de atrapamiento aéreo. No se observa panalización. No se observa derrame pleural. Esqueleto torácico sin lesiones destructivas.

Impresión:
Sin evidencias de tromboembolismo pulmonar. Signos de hipertensión pulmonar. Aneurisma del septo interauricular. Ateromatosis aortocoronaria y de troncos supraaórticos. Enfermedad pulmonar difusa con elementos de fibrosis, de patrón inconsistente con UIP. Linfonodos mediastínicos e hiliares levemente aumentados de tamaño.